Tomografía computada de tórax
Descripción de hallazgos: Árbol traqueo-bronquial principal permeable. Ambos pulmones presentan opacidades reticulares y en vidrio esmerilado bilaterales, de distribución periférica, homogénea, con mayor compromiso de los lóbulos inferiores, sin un claro gradiente apicobasal, asociado a bronquiectasias por tracción, sin cambios significativos respecto a estudio previo. No se aprecia imágenes de condensación ni panalización. Nódulo pulmonar sólido de 7 mm de diámetro, en el Lóbulo medio, sin cambios respecto al estudio previo. Superficies pleurales y pericardio sin alteraciones. Corazón de tamaño normal. Pequeña calcificación de la válvula aortica. Grandes vasos mediastínicos de trayecto y calibre normales. Pequeña placa calcificada de 3 mm en el arco aórtico. No se observa linfonodos mediastínicos aumentados de tamaño. Esqueleto torácico sin lesiones. Lesiones hepáticas hipodensas. Lesiones hipodensas renales izquierdas sugerentes de quistes. El esófago se observan moderadamente dilatado en su trayecto torácico , lo que puede traducir un trastorno motor.
Impresión diagnóstica: Enfermedad pulmonar difusa fibrosa con patrón NSIP, morfológicamente estable. Nódulo pulmonar derecho sin cambios.